TC de tórax
Hallazgos: Tráquea y bronquios principales permeables. Focos de opacidad en vidrio esmerilado y nódulos centrolobulillares bilaterales de distribución predominante peribroncovascular, mayores en los lóbulos superiores y con menor compromiso del lóbulo medio y língula. En lóbulos inferiores también se observan áreas de vidrio esmerilado y focos de relleno en ambas bases. Leve derrame pleural bilateral, con densidad líquida. No se observan nódulos pulmonares sospechosos. Corazón aumentado de tamaño. Leve cantidad de líquido pericárdico. Menor densidad del pool vascular respecto al miocardio, como signo tomográfico de anemia. Cambios post quirúrgicos de reemplazo valvular aórtico por prótesis biológica. Aumento de atenuación del tejido adiposo en mediastino anterior, de la raíz y aorta ascendente, posiblemente en contexto postquirúrgico. Suturas metálicas de esternotomía continuas. No se identifican colecciones ni neumomediastino. Ateromatosis calcificada aortocoronaria y de vasos supraaórticos. No se observan linfonodos mediastínicos aumentados de tamaño. Catéter venoso subclavio derecho con extremo distal en aurícula derecha. No se observan lesiones óseas infiltrativas ni destructivas en esqueleto torácico. Cambios degenerativos de la columna dorsal.
Impresión diagnóstica: Múltiples focos de vidrio esmerilado y de relleno alveolar de aspecto infeccioso inflamatorio. Derrame pleural bilateral leve. Cambios postquirúrgicos de reemplazo valvular aórtico, sin signos de complicación en este estudio no contrastado. Ateromatosis calcificada aórtica, de vasos coronarios y troncos supraaórticos.